Tomografía computada de tórax
Hallazgos: Vía aérea central permeable. Signos de lobectomía superior izquierda. Tenue opacidad residual en vidrio esmerilado en el lóbulo inferior derecho, sin variaciones. Resolución completa del foco de vidrio esmerilado subpleural del segmento lateral del lóbulo medio. No han aparecido focos de condensación ni nódulos sospechosos. Superficies pleurales sin alteraciones. Corazón de tamaño normal. No se observa derrame pericárdico. Grandes vasos mediastínicos de trayecto calibre conservado. No se identifica adenopatías mediastínicas. Tampoco se observa lesiones óseas destructivas. Esteatosis hepática difusa y colelitiasis sin cambios.
Impresión diagnóstica: Resolución completa del foco de vidrio esmerilado del lóbulo medio y tenue opacidad residual en el lóbulo inferior derecho.